TC de tórax
Hallazgos: Tráquea y bronquio principales permeables. Enfisema pulmonar, asociado a extensas áreas de opacidad en vidrio esmerilado, de predominio en los lóbulos superiores. Atelectasia pasiva de los lóbulos inferiores, mayor a derecha, determinado por derrame pleural bilateral de moderada cuantía. Líquido intercisural presente en cisura menor y ambas cisuras mayores. No se observan nódulos pulmonares. Tubo pleural con extremo distal en tercio superior del hemitórax izquierdo. Neumotórax izquierdo leve. Catéter venoso central izquierdo con extremo distal en vena cava superior. Catéter venoso central derecho con extremo distal insinuado en aurícula derecha. Corazón de tamaño conservado. Pericardio normal. Tronco de la arteria pulmonar dilatado ( 34 mm) . Resto de grandes vasos mediastínicos de calibre y trayecto conservado. Placas de ateroma calcificadas en aorta y vasos supra aórticos. Linfonodos de hasta 13 mm de diámetro menor de ubicaciones subaórtica, paratraqueales derecha e hiliares bilaterales. Esqueleto torácico sin lesiones infiltrativas ni traumáticas evidentes. Enfisema de partes blandas en hemitórax izquierdo.
Impresión: Hallazgos pulmonares impresionan estar en contexto de cuadro inflamatorio infeccioso. Derrame pleural moderado bilateral, con atelectasia pasiva de los lóbulos pulmonares inferiores. Neumotórax izquierdo leve. Enfisema pulmonar. Linfonodos mediastínicos e hiliares aumentados de tamaño.